Tomografía computada de tórax

Hallazgos:
Se observan múltiples fracturas costales desde el 2° al 9° arcos costales, con fracturas dobles a nivel del 3°, 4°, 5° y 6° arcos costales. Pequeño neumotórax contenido asociado a foco de fractura ubicado a nivel del aspecto lateral del 4° arco costal, asociado a opacidad en vidrio esmerilado adyacente. Árbol traqueo-bronquial principal permeable. Pulmones hipoinsuflados, se observan focos de condensación atelectásica basales bilaterales de mayor cuantía en la base izquierda. Derrame pleural bilateral de mayor cuantía a izquierda. Corazón de tamaño normal. Pericardio sin alteraciones. Grandes vasos mediastínicos de trayecto y calibre normales. Ateromatosis cálcica de aorta y de arterias coronarias. No se observan linfonodos mediastínicos aumentados de tamaño. Leve enfisema subcutáneo a nivel de la pared costal lateral izquierda.

Impresión:
Focos de condensación atelectásica basales bilaterales de mayor cuantía a izquierda. Derrame pleural bilateral de mayor cuantía a izquierda. Leve enfisema subcutáneo a nivel de la pared costal lateral izquierda. Ateromatosis cálcica aortica y de arterias coronarias.